Informe de TC de tórax
Hallazgos: Aorta torácica de calibre y trayecto conservados en todos sus segmentos. Placas de ateroma parcialmente calcificadas de la aorta torácica. No se identifica dilatación de las arterias bronquiales. Tronco de la arteria pulmonar de 27 mm de diámetro. Corazón de tamaño normal. Linfonodos mediastínicos de tamaño normal. Superficies pleurales y pericardio sin alteraciones. Árbol traqueo-bronquial principal permeable. Pulmones adecuadamente insuflados, sin imágenes de condensación ni nódulos mayores de 5 mm. Atelectasia parcial del lóbulo superior izquierdo, de aspecto cicatricial, con bronquiectasias y calcificaciones. Esqueleto torácico sin lesiones evidentes. Colecistolitiasis.
Impresión: Atelectasia parcial del lóbulo superior izquierdo de aspecto cicatricial. Ateromatosis aórtica. Colecistolitiasis.